TC de tórax
Hallazgos: Dilatación bronquial cilíndrica bibasal, mayor en el lóbulo inferior izquierdo. No han aparecido focos de condensación ni derrame pleural. Bandas atelectásicas bibasales. Enfisema centrolobulillar pulmonar leve. Grandes vasos mediastínicos permeables y de calibre conservado. Corazón con aumento de grosor de la pared del VI. Derrame pericárdico moderado a extenso, sin engrosamiento o realce de las hojas pericárdicas. Calcificaciones en arterias coronarias y en la pared de la aorta. No se observaron de adenopatías. Sin lesiones óseas de carácter agresivo.
Impresión: Extenso derrame pericárdico. Enfisema pulmonar. Ateromatosis aortocoronaria. Hipertrofia ventricular izquierda.